Descripción de hallazgos:
Moderado engrosamiento parietal del esófago distal que alcanza un espesor de aproximadamente 12 mm. y se encuentra flanqueado por una prótesis esofágica bien posicionada, cuyo extremo distal se encuentra a nivel gástrico. Hay ganglios periesofágicos aumentados de tamaño, de hasta 10 mm. de diámetro menor. Aorta torácica con calcificación parietal leve. Arteria pulmonar de calibre normal. Corazón de tamaño conservado. No hay derrame pleural ni pericárdico. Tráquea y bronquios principales permeables. No observo lesiones endo-bronquiales. Pulmones adecuadamente insuflados con algunas bandas atelectásicas en lóbulo inferior izquierdo y língula, múltiples nódulos pulmonares distribuidos al azar, algunos con pequeña cavitación central, el de mayor tamaño apoyado en la cisura izquierda tiene un diámetro de 12 mm., con respecto a estudio previo han disminuido levemente de tamaño y no se observa nódulos nuevos. No hay signos de linfangitis. Incidentalmente se observa un aumento de tamaño difuso del tiroides sin cambios. Fractura parcialmente consolidada de arco lateral de la octava costilla derecha. No se observa lesiones óseas destructivas.

Impresión:
Control de neoplasia diseminada, fractura costal inferior derecha. Bocio.